TOMOGRAFÍA COMPUTADA DE TÓRAX
HALLAZGOS: Aorta torácica de calibre y trayecto conservados en todos sus segmentos, con algunas placas ateromatosas aórticas no complicadas, ateromatosis leve de troncos supraaórticos y placa cálcica en el ostium de la arteria coronaria izquierda. La aterosclerosis coronaria determina estenosis leve. Medidas de la aorta: Segmento Medida (mm) Anillo valvular aórtico 27x 21 Porción sinusal 31.3/31.8/32.2 Unión sino-tubular 27.3 Aorta ascendente proximal 28.2 Aorta ascendente distal 28.6 Arco aórtico transverso 29 Arco aórtico distal 25.6 Istmo 25.3 Aorta descendente 23.3 Aorta infradiafragmática 22 Aorta a la altura del tronco celíaco 21.2 Aorta a la altura de la arteria mesentérica superior 21.2 Aorta a la altura de las arterias renales 20 Aorta infrarrenal 19.6 Tronco de la arteria pulmonar de 20 mm de diámetro. Corazón de tamaño normal. Linfonodos mediastínicos de tamaño normal. Superficies pleurales y pericardio sin alteraciones. Árbol traqueo-bronquial principal permeable. Pulmones adecuadamente insuflados, sin imágenes de condensación ni nódulos. Fractura por aplastamiento de T6 que estaba presente en estudio anterior. Incidentalmente se observa una disminución focal del calibre de la arteria renal izquierda proximal. Quistes renales.
IMPRESIÓN: Aterosclerosis aórtica, troncos supraaórticos y coronaria izquierda, leve. Disminución focal del calibre de la arteria renal izquierda. Se sugiere estudiar en forma dirigida sólo si clínicamente se justifica.